Informe de TC de tórax
Hallazgos: Tráquea permeable, algunas secreciones en la vía aérea distal. El nódulo pulmonar solido en segmento apicoposterior del LSI mide 10 mm (previo 8 mm), el nódulo del segmento basal lateral del LII mide 9 mm (medía 7 mm), dos nódulos pulmonares sólidos en segmento superior del LID, uno de 5mm y otro de 4mm han aumentado de tamaño (previo 2 y 3 mm). Otros nódulos bilaterales de hasta 4 mm, también varios de mayor tamaño. Opacidades lineares irregulares en las regiones mediales de los lóbulos superiores y en segmento superior del lóbulo inferior izquierdo, posiblemente post actínicas, sin cambios con respecto a estudio previo. Leve enfisema paraseptal. Superficie pleural y pericárdica sin alteraciones. Grandes vasos mediastínicos permeables. Arteria subclavia derecha aberrante, como variante anatómica. Arterias bronquiales levemente aumentadas de calibre hasta 2 mm. Calcificaciones parietales de la aorta descendente. Corazón de tamaño normal. No se observa linfonodos mediastínicos aumentados de tamaño. No se observa lesiones óseas infiltrativas evidentes. Cambios degenerativos en columna dorsal. Quistes renales bilaterales y nódulo exofítico renal izquierdo de 14 mm con densidad de 50 UH.
Impresión: Nódulos pulmonares bilaterales compatibles con implantes secundarios, que han aumentado de tamaño con respecto a estudio previo. Leve enfisema pulmonar. Ateromatosis aórtica. Quistes renales bilaterales y nódulo renal izquierdo de naturaleza indeterminada.